Tomografía computada de tórax
Hallazgos: Examen técnicamente adecuado, con buena opacificación de la arteria pulmonar y sus ramas. No se observan defectos de llene en el árbol arterial pulmonar compatibles con trombos. Tronco de la arteria pulmonar de 22 mm de diámetro. Cámaras cardiacas de tamaño conservado, con relación VD/VI < 1. Grandes vasos mediastínicos sin alteraciones.Ateromatosis aortca Se observa adenopatia subcarinal de 12 mm y hiliar derecha Superficies pleurales y pericardio sin alteraciones. Árbol traqueo-bronquial principal permeable. Pulmones adecuadamente insuflados, condensación de lóbulo inferior derecho que comprometo los segmentos basales lateral, superior y parcialmente el anterior No se identifican nódulos sólidos mayores a 3 mm Quiste enfisematoso de 6 mm segmento apico posterior del LSI Cambios fibrosos retractiles en segmentos apicales bilateral Esqueleto torácico sin lesiones Tres imagenes nodulares hipodensas, la mayor de 4.5 mm en lóbulo tiroideo derecho Hernia diafragmatica izquierda , con anillo de 38 mm y contenido de tejido adiposo
Impresión: Examen sin evidencias de tromboembolismo pulmonar. Extenso foco de condensación en LID Ateromatosis aortica Nodulos tiorideos derechos Hernia de Bochdaleck izquierda